Tomografía computada de tórax

Hallazgos:
Examen limitado por artefacto de movimiento. Árbol tráqueo-bronquial principal permeable. Aorta torácica y abdominal dilatada sin criterio de aneurisma. La aorta ascendente mide 47mm y ha aumentado respecto a examen anterior. La aorta descendente mide 30mm y la abdominal 23mm, sin cambios en relación a estudio previo. Placas de calcio en la pared aórtica y en arterias coronarias. Tronco de la arteria pulmonar dilatado hasta 34mm así como también las ramas pulmonares izquierda y derecha. Corazón aumentado de tamaño, con crecimiento de ambos ventrículos y relación VD/VI mayor a 1. Pulmones bien insuflados, con opacidades lineales bilaterales de aspecto cicatricial. No se observan condensaciones ni nódulos de aspecto sospechoso. No se observa derrame pleural. Pericardio sin alteraciones. No se observa linfonodos mediastínicos aumentados de tamaño. Glándula tiroides disminuida de volumen.

Impresión diagnóstica:
Dilatación de aorta torácica y abdominal.La dilatación de la aorta ascendente ha progresado respecto a estudio del año 2013. Signos de hipertensión pulmonar asociado a signos de sobrecarga derecha. Cardiomegalia. Bandas bilaterales de aspecto cicatricial. Aterosclerosis aórtica y coronaria.